Informe de TC de tórax
Hallazgos: Nódulo periférico de 5 mm. de diámetro en el segmento medial del lóbulo medio. En este mismo segmento se observa un pequeño nódulo calcificado. El árbol tráqueo bronquial principal se observa permeable. En mediastino se observa un linfonodo aorto-pulmonar de 13 mm. de diámetro. También se observa algunos linfonodos paratraqueales menores de 10 mm. de diámetro en el eje menor. Las estructuras vasculares mediastínicas no presentan alteraciones. Cámaras cardíacas de tamaño normal.
Impresión diagnóstica: Pequeño nódulo pulmonar de naturaleza indeterminada en lóbulo medio. Linfonodo mediastínico aorto-pulmonar discretamente aumentado de tamaño.